TC de tórax

Hallazgos:
Tráquea y bronquios principales de configuración normal. No se identifican imágenes de condensación ni masas pulmonares. Nódulo de 2 mm, calcificado, en el segmento basal posterior del lóbulo inferior izquierdo. No se observa derrame pleural ni neumotórax. Aorta torácica, arteria pulmonar y troncos arteriales supraaórticos de configuración normal. Corazón de tamaño normal, no hay signos de derrame pericárdico. No se identifican adenopatías hiliares o mediastínicas.

Impresión:
Examen sin evidencias de diseminación intratoráxica de patología de base.